Descripción de hallazgos: Se logra adecuado contraste a nivel de arteria pulmonar y sus ramas segmentarias. No se identifican defectos de llene endoluminales compatibles con trombos. Arteria pulmonar de calibre normal, mide hasta 24 mm de diámetro máximo. La relación ventrículo derecho - ventrículo izquierdo es menor a 1. No se observa desviación del tabique interventricular hacia la izquierda. Aorta toráxica, troncos arteriales supra aórticos y arteria pulmonar de calibre normales y permeables, sin imagen de flap ni trombos murales Corazón de tamaño normal, sin derrame pericardico. Árbol tráqueo-bronquial principal de calibre normal y permeable. Pulmones bien insuflados, sin condensación ni nódulos. No hay derrame pleural ni neumotórax. No se observa linfonodos mediastínicos mayores a 10 mm.
Impresión: Examen negativo para disección aórtica y tromboembolismo pulmonar actual.